Informe de TC de tórax
Hallazgos: Árbol traqueo-bronquial principal permeable. Pulmones adecuadamente insuflados, sin nódulos mayores a 4 mm. Atelectasias basales subsegmentarias bilaterales. Derrame pleural laminar izquierdo. Pericardio sin alteraciones. Corazón de tamaño normal. Grandes vasos mediastínicos de trayecto y calibre normales. No se observan linfonodos mediastínicos aumentados de tamaño. Esqueleto torácico sin lesiones.
Impresión: Finas bandas atelectasias basales subsegmentarias bilaterales. Derrame pleural laminar izquierdo.